Tomografía computada de tórax
Descripción de hallazgos: Examen técnicamente adecuado, con buena opacificación de la arteria pulmonar y sus ramas. No se observan defectos de llene en el árbol arterial pulmonar compatibles con trombos. Tronco de la arteria pulmonar aumentado de tamaño, mide 31 mm de diámetro. Corazón aumentado de tamaño, presenta una relación VD/VI < 1. Grandes vasos mediastínicos sin alteraciones. No se observan linfonodos mediastínicos aumentados de tamaño. Superficies pleurales y pericardio sin alteraciones. Árbol traqueo-bronquial principal permeable. Pulmones adecuadamente insuflados. Se observa imagen en vidrio esmerilado mal definida en el segmento posterior del lóbulo superior derecho y en lo segmentos posterior y lateral del lóbulo inferior derecho. Nódulo calcificado de 3 mm en el segmento apico-posterior izquierdo. Pequeñas bandas atelectásicas en el lóbulo medio y basales derechas. Esqueleto torácico sin lesiones.
Impresión: Examen sin evidencias de tromboembolismo pulmonar. Aumento del diámetro de la arteria pulmonar, inespecifico, podría corresponder a hipertensión pulmonar. Cardiomegalia. Los hallazgos descritos en el parénquima pulmonar podrían estar en contexto de un cuadro infeccioso. Imagen cálcica de aspecto secuelar en LSI. Bandas atelectásicas subsegmentarias en el lóbulo medio y basales derechas.